Informe de TC de tórax

Hallazgos:
Árbol tráqueo-bronquial principal permeable. No se observa foco de condensación. Nódulo de 2 mm en el segmento anterior del LSD (imagen 173). Nódulo de 4 mm en el segmento apicoposterior de lóbulo superior izquierdo (imagen 107). Nódulo de 3 mm en el segmento basal posterior del LID (imagen 282). Dos nódulos de 3 mm en el segmento ápico posterior del LSI (imágenes 121 y 126). No se observa engrosamientos ni derrame pleural. Corazón de tamaño normal. Calcificaciones coronarias y de la válvula aórtica. Grandes vasos mediastínicos de calibre normal. Ateromatosis cálcica aórtica y de troncos supraaórticos. Linfonodo subaórtico de 9 mm. No se observa linfonodos mediastínicos mayores de 10 mm. No se observa lesiones infiltrativas en el esqueleto torácico. Nódulo calcificado en el lóbulo tiroideo derecho y pequeños nódulos hipodensos tiroideos izquierdos. Engrosamiento parietal concéntrico de esófago distal, que se extiende hasta el cuerpo gástrico, concordante con diagnóstico de referencia.

Impresión:
Pequeños nódulos pulmonares bilaterales de naturaleza indeterminada. Ateromatosis cálcica aortocoronaria y de troncos supraaórticos.